Informe de TC de tórax
Hallazgos: Al igual que en el estudio previo, persiste un engrosamiento difuso de las paredes anterior y laterales de la tráquea y los bronquios principales, que determina estenosis del lumen de la tráquea y ambos bronquios principales mayor a izquierda, lo que no ha variado significativamente. Durante la adquisición dinámica en espiración se demostró colapso completo del bronquio principal izquierdo, con persistencia del lumen permeable de la tráquea y el bronquio derecho. Atrapamiento aéreo en el campo pulmonar izquierdo. Parénquima pulmonar bien insuflado, sin imágenes de condensación. Pequeño focos de vidrio esmerilado peri bronquiales en segmento posterior del lóbulo superior derecho de aspecto inflamatorio. Broncoceles calcificados en el lóbulo inferior izquierdo. En el segmento lateral del lóbulo inferior derecho persiste un nódulo cavitado, de 4 mm. En el segmento medial del lóbulo medio hay un nódulo sólido de 5 mm, que no era evidente en estudio previo. Cánula de traqueostomía bien posicionada.
Impresión: Control de policondritis recidivante, que muestra persistencia de engrosamiento de las paredes traqueo bronquiales, y estenosis del lumen, con colapso del bronquio izquierdo y atropamiento aéreo en espiración del campo pulmonar izquierdo. Pequeño nódulo cavitado del lóbulo inferior derecho, estable. Nódulo sólido del lóbulo medio de reciente aparición. Broncoceles calcificados del lóbulo inferior izquierdo.